Hallazgos:
Vía aérea principal permeable. No se observan imágenes de condensación. Nódulo poligonal de 3 mm en el segmento apical del lóbulo superior derecho. Nódulo de 3 mm en el segmento superior del lóbulo inferior izquierdo. Nódulo de 5,5 mm en el segmento basal lateral del lóbulo inferior izquierdo. No se observa derrame pleural ni neumotórax. Grandes vasos mediastínicos de trayecto y calibre normales. Catéter venoso subclavio izquierdo con extremo en vena cava superior. Corazón de tamaño normal. Linfonodo subcarinal de 10 mm. Múltiples imágenes líticas en el esqueleto torácico, predominantemente en los cuerpos vertebrales y elementos posteriores, compatible con diagnóstico de referencia.

Impresión diagnóstica:
Nódulos pulmonares bilaterales de naturaleza indeterminada. Imágenes líticas del esqueleto torácico que impresionan en contexto de mieloma.